Hallazgos: Vía aérea principal permeable. No se observa focos de condensación. Atelectasia parcial de los lóbulos inferiores. No se observa nódulos sospechosos. Leve derrame pleural a izquierda, discretamente mayor que en examen previo. Derrame pleural laminar derecho. Grandes vasos mediastínicos permeables y de calibre conservado. Placas de ateroma de predominio hipodenso en la aorta y troncos supraaórticos, estos últimos elongados. Corazón de tamaño conservado. Ateromatosis coronaria con signos de revascularización miocárdica. Algunos linfonodos mediastínicos menores de 10 mm. No se observa colecciones mediastínicas delimitadas, algunos signos de edema y líquido laminar en el tejido adiposo del mediastino anterior, de aspecto residual postquirúrgico. Se ha retirado el tubo traqueal y los drenajes pleurales y mediastínico. Electrodos epicárdicos. Hernia hiatal, con ascenso de fondo gástrico al tórax. Esqueleto torácico sin lesiones infiltrativas. Alambres de esternotomía bien alineados.
Impresión: Leve derrame pleural bilateral mayor a izquierda. Atelectasias bibasales. Ateromatosis aortocoronaria con signos de revascularización miocárdica.